TOMOGRAFÍA COMPUTADA DE TÓRAX
HALLAZGOS: Arbol tráqueo bronquial principal permeable. No se observa foco de condensación. En el lóbulo superior derecho se identifica dos pequeños nódulos subpleurales no mayores de 4 mm. de diámetro. En el lóbulo superior izquierdo se observa también dos pequeños nódulos subpleurales paracisurales de aproximadamente 3 a 4 mm. de diámetro. No se observa derrame pleural. Las estructuras vasculares mediastínicas no presentan alteraciones. Remanente tímico en mediastino anterior. No observo linfonodos mediastínicos aumentados de tamaño. Cámaras cardíacas de tamaño normal.
IMPRESIÓN: Pequeños nódulos subpleurales de naturaleza indeterminada en ambos lóbulos superiores.